Hallazgos:
Derrame pleural izquierdo de gran cuantía, con leve desviación de las estructuras mediastínicas hacia la derecha. Numerosos nódulos pleurales en hemitórax izquierdo que realzan con medio de contraste, el mayor de ellos de aproximadamente 2.8 cm. El lóbulo inferior izquierdo se observa parcialmente colapsado y condensado, persistiendo ventilado solo su segmento superior. También se observa colapso y condensación del segmento lingular. En el segmento ápico posterior y anterior del lóbulo superior izquierdo se observa opacidades en vidrio esmerilado posiblemente por hipoventilación. Acentuado compromiso enfisematoso en el pulmón derecho el que presenta además algunas densidades reticulares periféricas asociadas a bronquiectasias lo que sugiere fibrosis asociada. Adenopatías mediastínicas e hiliares bilaterales . Cámaras cardíacas de tamaño normal. Arbol tráqueo bronquial principal permeable. Acúmulo de secreciones en el bronquio fuente derecho. Calcificaciones parietales aórticas.

Impresión:
Derrame pleural masivo a derecha con nódulos en la superficie pleural compatibles con metástasis. Adenopatías hiliares y mediastínicas. Condensación y atelectasia del lóbulo inferior izquierdo y el segmento lingular. Enfisema pulmonar. y fibrosis cortical en el pulmón derecho.